HALLAZGOS:
Examen técnicamente adecuado, con buena opacificación de la arteria pulmonar y sus ramas. No se observan defectos de llene en el árbol arterial pulmonar compatibles con trombos. Tronco de la arteria pulmonar de 26 mm de diámetro. Cámaras cardiacas de tamaño conservado, con relación VD/VI < 1. Grandes vasos mediastínicos de trayecto calibre normales, con extenso compromiso ateromatoso de la aorta y vasos supraaórticos. Adenopatía subcarinal de aproximadamente 17 mm. Leve derrame pleural bilateral, asociado a atelectasias subsegmentarias de ambos lóbulos inferiores y de las porciones posteriores de los lóbulos superiores. Pericardio sin alteraciones. Árbol traqueo-bronquial principal permeable. Tubo traqueal a 25 mm de la carina. Artefacto de movimiento. En estas condiciones se evidencia la aparición de múltiples nódulos sólidos y masas pulmonares bilaterales distribuidas al azar, de hasta 39 mm, asociadas a aumento difuso de la atenuación en vidrio esmerilado y engrosamiento septal nodular bilateral. Adenopatías hiliares bilaterales. Esqueleto torácico sin lesiones traumáticas ni infiltrativas evidentes.

IMPRESIÓN DIAGNÓSTICA:
Examen sin evidencias de tromboembolismo pulmonar. Aparición de múltiples nódulos sólidosy masas pulmonares distribuidas al azar en ambos campos pulmonares, que como primera posibilidad pueden corresponder a metástasis. Signos sugerentes de linfangitis carcinomatosa. Adenopatías hiliares bilaterales. Adenopatía subcarinal. Leve derrame pleural bilateral, asociado a atelectasias segmentarias de ambos lóbulos inferiores. Ateromatosis aórtica y de vasos supraaórticos.